TC DE TÓRAX
DESCRIPCIÓN DE HALLAZGOS: Tráquea y bronquios principales permeables. Pulmones adecuadamente insuflados. No se identifica imagen de condensación. Nódulo pulmonar de 3 mm (imagen 97) en segmento apical del lóbulo superior derecho, de 2 mm (imagen 162) en segmento ápico-posterior del LSI y de 5 mm (imagen 403) en segmento basal lateral izquierdo. Nódulo calcificado de 2 mm (imagen 189) segmento anterior del lóbulo superior derecho, benigno. Enfisema centrolobulillar y paraseptal. Leve engrosamiento septal liso en los lóbulos inferiores. No se identifica derrame pleural. Corazón de tamaño normal. Calcificación de la válvula aórtica y ateromatosis calcificada coronaria. Pequeña cantidad de líquido pericárdico. Aumento de grosor de las paredes del VI. Grandes vasos mediastínicos de trayecto y calibre conservado. Ateromatosis calcificada aórtica y de vasos supraaórticos. Linfonodo hiliar derecho de 10 mm. No se identifica linfonodos mediastínicos aumentados de tamaño. No se observa adenopatías axilares. Esqueleto torácico sin lesiones de aspecto agresivo ni traumáticas. Hernia hiatal.
IMPRESIÓN: Pequeños nódulos pulmonares bilaterales de naturaleza indeterminada. Enfisema pulmonar. Ateromatosis aórtica y coronaria. Algunos signos congestivos pulmonares.